Tomografía computada de tórax
Hallazgos: Vía aérea principal permeable. Leve engrosamiento de las paredes bronquiales difuso. No se observa focos de condensación ni nódulos de carácter sospechoso. Algunos nódulos pulmonares calcificados bibasales, benignos. Bandas atelectásicas bibasales. No se observa derrame pleural. Nódulo hipodenso tiroideo derecho de 12 mm. Grandes vasos mediastínicos de calibre normal. Escasas calcificaciones parietales aórticas. Corazón de tamaño normal, con calcificaciones coronarias. No se observa derrame pericárdico. Linfonodos mediastínicos e hiliares de tamaño normal, a derecha algunos con calcificaciones. Sin lesiones óseas de carácter agresivo. En cortes superiores del abdomen se observa algunos divertículos de colon, sin signos de complicación.
Impresión: Nódulo tiroideo derecho. Ateromatosis aortocoronaria.